TC de tórax
Hallazgos: Tráquea y bronquios principales permeables, de calibre normal. La extensión y la distribución del compromiso pulmonar es similar a examen previo pero actualmente predomina la condensación por sobre el vidrio esmerilado, no han aparecido opacidades alveolares en nuevas regiones pulmonares. No se observa derrame pleural ni neumotórax. No se observa linfonodos mediastínicos mayores de 10 mm. Corazón de tamaño normal. No se observa derrame pericárdico. Grandes vasos mediastínicos de trayecto y calibre normal. Placas parietales calcificadas en aorta. Esqueleto torácico sin lesiones infiltrativas ni traumáticas evidentes. Espondilosis de columna vertebral. Disminución de la densidad del parénquima hepático, compatible con esteatosis. Pequeña hernia hiatal. Catéter venoso central periférico derecho con extremo distal en similar posición que el estudio previo. Se ha retirado el tubo traqueal y la sonda enteral.
Impresión: Aumento del componente condensación del compromiso pulmonar multifocal. Resto del estudio sin variaciones significativas.